INFORME DE TC DE TÓRAX
HALLAZGOS: Tráquea y bronquios fuentes permeables. Ascenso del hemidiafragma derecho. Bronquiectásicas cilíndricas en el lóbulo superior derecho y, en menor medida, en el lóbulo medio. Tenues densidades nodulares centrolobulillares periféricas en los mismos segmentos por impactación de via aérea distal.. No se observa focos de condensación. Pequeños nódulos pulmonares de hasta 3 mm bilaterales. No se observa derrame pleural. Grandes vasos mediastínicos de trayecto y calibre normales, con algunas placas de ateroma parietales aórticas parcialmente calcificadas y en troncos supraaórticos. Corazón de tamaño normal. Linfonodos mediastínicos de tamaño normal. Linfonodos axilares derechos de hasta 16 mm. Masa sólida de límites mal definidos en la región mamaria derecha, con algunas calcificaciones y pequeños nódulos sólidos a su alrededor, asociada a engrosamiento del plano cutáneo. Múltiples focos nodulares escleróticos en cuerpos vertebrales dorsales, esternón, escápulas y arcos costales bilaterales.
IMPRESIÓN: Masa sólida mamaria derecha de aspecto neoplásico. Adenopatías axilares derechas. Bronquiectasias del lóbulo superior derecho y lóbulo medio, con algunos signos de bronquiolitis. Imágenes escleróticas del esqueleto torácico sugerentes de implantes secundarios. Ateromatosis cálcica aórtica y de troncos supraaórticos.